TC de tórax
Descripción de hallazgos: Árbol traqueobronquial principal permeable. Pulmones adecuadamente insuflados, sin imágenes de condensación. Se observan dos nódulos menores de 3 mm (imágenes 101 y 69) de aspecto benigno. Superficies pleurales y pericardio sin alteraciones. Corazón de tamaño normal. Grandes vasos mediastínicos de trayecto y calibre normales. El tronco de la arteria pulmonar mide 27 mm. Aorta con calcificaciones parietales. No se observan linfonodos mediastínicos aumentados de tamaño. Espondilosis dorsal. Nódulos tiroideos bilaterales, el mayor a derecha de 13 mm, sin cambios en comparación a examen previo.
Impresión diagnóstica: Nódulos pulmonares de aspecto benigno. Nódulos tiroideos. Ateromatosis aórtica.